TOMOGRAFÍA COMPUTADA DE TÓRAX
HALLAZGOS: Árbol traqueo-bronquial principal permeable. Pulmones adecuadamente insuflados, sin imágenes de condensación ni nódulos de carácter sospechoso. Superficies pleurales y pericardio sin alteraciones. Corazón de tamaño normal. Grandes vasos mediastínicos de trayecto y calibre normales, con ateromatosis marginal de la aorta descendente. Engrosamiento parietal concéntrico masiforme del esófago en su tercio medio, de aproximadamente 6 cm de longitud craneocaudal, oblitera el lumen y se asocia a dilatación proximal; este engrosamiento comprime la pared posterior del bronquio fuente izquierdo y contacta la carina y el margen anterior de la aorta descendente en aproximadamente un 50% de su circunferencia, sin un plano de clivaje adiposo entre estas estructuras por este método. También contacta la pared posterior de la aurícula izquierda, donde sí se reconoce un plano de clivaje adiposo. Adenopatías hiliar derecha y paraesofágica izquierda de hasta 14 mm. Gastrostomía bien posicionada en el cuerpo gástrico. Tenues focos escleróticos que en arcos costales anteriores y en el aspecto anterior del cuerpo vertebral T11, inespecíficos.
IMPRESIÓN: Engrosamiento parietal masiforme del esófago medio de aspecto neoplásico, según lo descrito. Adenopatías hiliares derechas y mediastínicas. Ateromatosis aórtica.